Tomografía computada de tórax
Hallazgos: Aorta torácica de trayecto y calibre conservado. No se identifican imágenes de disección. Presenta múltiples placas ateromatosas calcificadas marginales en el arco aórtico, aorta descendente y segmento visible de la aorta abdominal, junto con algunas placas isodensas, en la que se destaca una placa de bordes irregulares en el tercio proximal de la aorta descendente, que no determina estenosis significativa. Ateromatosis en el origen de la arteria subclavia izquierda, sin estenosis significativa. Calcificaciones en arterias coronarias y sus ramas. Tronco de la arteria pulmonar mide 24 mm. Corazón de tamaño normal. Leve cantidad de líquido pericárdico. Tráquea y bronquios permeables. Leve secreción traqueal. Leve enfisema pulmonar paraseptal y centrolobulillar en los lóbulos superiores. No se observan nódulos mayores de 5 mm. Foco de condensación basal izquierdo asociado a leve derrame pleural laminar izquierdo y disminución de volumen del LII. No se observan linfonodos aumentados de tamaño.
Impresión diagnóstica: Examen sin evidencias de síndrome aórtico agudo. Foco de condensación basal izquierdo asociado a leve derrame pleural laminar izquierdo y disminución de volumen del LII. Leve ateromatosis aortica y coronaria, sin estenosis significativas. Leve derrame pericárdico. Enfisema pulmonar.